Hallazgos: Tráquea y bronquios principales de calibre conservado, permeables. Grandes vasos de calibre y trayecto normales. Leve ateromatosis cálcica de aorta. Pulmones adecuadamente insuflados. Se observan bandas atelectásicas subsegmentarias asociadas a áreas de condensación por relleno alveolar hiperdenso en ambos segmentos basales. Derrame pleural leve a derecha laminar a izquierda. No se observa nódulos pulmonares mayores de 3 mm. Corazón de tamaño conservado. No se observan adenopatías mediastínicas. En los segmentos visibles del abdomen se observa material de embolización espontáneamente hiperdenso que ocupa gran parte del lóbulo hepático derecho.
Impresión diagnóstica: Focos de condensación y bandas atelectásicas bilaterales compatibles con micro-embolia por lipiodol. Leve derrame pleural bilateral. .